Tomografía computada de tórax
Hallazgos: Árbol traqueo-bronquial principal permeable. Pulmones adecuadamente insuflados, sin imágenes de condensación. Múltiples pequeños nódulos sólidos bilaterales de hasta 7 mm, de distribución aleatoria. A modo de ejemplo, en el lóbulo superior derecho de 4 mm (imagen 108), en el lóbulo medio de 5 mm (imagen 174 y 217), en la língula de 6 mm (imagen 193) y en el lóbulo inferior izquierdo de 7 mm (imagen 211). Nódulos bilaterales completamente calcificados y otros con calcificación central. Bandas atelectásicas subsegmentarias bibasales. No se identifica derrame pleural ni neumotórax. Prominencia de las cavidades cardíacas izquierdas, sin derrame pericárdico. Tronco arteria pulmonar levemente aumentada de calibre, mide 31 mm de diámetro. Calcificaciones del plano valvular aórtico. Grandes vasos mediastínicos de trayecto y calibre normales. Calcificaciones parietales aórticas y de vasos supraaórticos. No se observan linfonodos mediastínicos ni axilares aumentados de tamaño. Nódulo anterior de la aorta ascendente de 12 mm, bien delimitado, homogéneo y sin calcificaciones. Esqueleto torácico sin lesiones infiltrativas ni traumáticas. Moderada distensión vesicular. Colelitiasis.
Impresión diagnóstica: Valvulopatía aórtica. Numerosos pequeños nódulos pulmonares bilaterales que impresionan corresponder a granulomas. Es difícil precisar si alguno de ellos tiene origen inflamatorio o de otra naturaleza, dado que todos son similares. Nódulo mediastínico anterior que puede corresponder a una adenopatía o una lesión dependiente del timo. Ateromatosis aórtica y de vasos supraaórticos.